Hallazgos: Secreciones en el bronquio fuente derecho. Moderado hidroneumotórax derecho, con disminución de la cuantía del componente líquido con respecto a examen previo, el que presenta algunos signos de loculaciòn y componente hiperdenso. El componente aéreo ha aparecido en este control. Tubo de drenaje pleural ubicado en la región posterior derecha. Atelectasia parcial secundaria del pulmón derecho, de mayor cuantía en el lóbulo superior, en donde persiste la imagen de condensación descrita en examen previo, de menor extensión. Derrame pleural izquierdo de leve mayor extensión, con signos de tabicación. Ha disminuido la condensación del lóbulo superior izquierdo, observándose en la língula bronquiectasias asociadas a bandas atelectásicas subsegmentarias. Atelectasias subsegmentarias bibasales, de menor extensión que en examen previo. Severo enfisema de partes blandas toraxicas derechas, cervicales derechas, en extremidad superior derecha, asociadas a neumomediastino leve. Nódulo pulmonar de 5 mm en el lóbulo superior izquierdo, sin variaciones. Corazón de tamaño normal. Calcificaciones coronarias. No se observa derrame pericárdico. Vasos mediastínicos sin cambios. Linfonodos mediastínicos aumentados de tamaño, sin variaciones con respecto a estudio previo. Vías venosas centrales sin variaciones, con extremos distales en aurícula derecha. Esqueleto toráxico sin lesiones infiltrativas ni traumáticas evidentes.
Impresión: Hidroneumotorax derecho moderado con las características descritas. Aumento de extensión y loculación del derrame pleural izquierdo. Focos de condensación de menor extensión que en examen previo. Severo enfisema de partes blandas asociado a leve neumomediastino. Resto del examen sin cambios significativos.